Informe de TC de tórax
Hallazgos: Árbol traqueobronquial principal permeable. Escasas secreciones en tráquea superior. Bronquiectasia cilíndrica aislada en el segmento apical del lóbulo superior derecho. Engrosamientos pleuropulmonares en los ápices, sin cambios. Atelectasia parcial del segmento anterior del lóbulo superior derecho, con bandas parenquimatosas asociadas a bronquiectasias y área de atenuación en vidrio esmerilado adyacente, sin cambios respecto a examen previo. No se observa nódulos subsólidos. En particular, sólo se identifica el área de vidrio esmerilado relacionada con la atelectasia. Nódulos de 2 mm en el segmento superior del lóbulo inferior derecho (imagen 148) y lingular (imagen 167). Escaso retículo intralobulillar en relación a cambios degenerativos de la columna dorsal. No se observa derrame pleural. Corazón de tamaño normal. Pericardio sin alteraciones. Grandes vasos mediastínicos de calibre y trayecto normales. Ateromatosis cálcica aórtica y de vasos supraaórticos. No se observa linfonodos mediastínicos aumentados de tamaño. Escaso tejido tímico en el mediastino anterior. Esqueleto torácico sin lesiones traumáticas ni infiltrativas evidentes. Foco esclerótico en el octavo arco costal anterior derecho, de aspecto no agresivo.
Impresión: Atelectasia de aspecto residual en el segmento anterior del lóbulo superior derecho, sin cambios. Engrosamiento pleuropulmonar apical bilateral, inespecífico. Pequeños nódulos pulmonares bilaterales, de naturaleza indeterminada.. Ateromatosis cálcica aórtica y de vasos supra aórticos.